TC de tórax
Hallazgos: Traquea y bronquios principales permeables, de calibre conservado. Corazón de tamaño normal. Pericardio sin alteraciones. Arteria subclavia derecha aberrante, como variante anatómica. Ateromatosis cálcica del cayado aórtico. Arterias coronarias con calcificaciones a nivel del plano valvular. Adenopatias mediastínicas superiores. paratraqueal, prevasculares, subcarinales e hiliares de hasta 13 mm. Adenopatía calcificada en el hilio izquierdo. Moderado derrame pleural bilateral con atelectasia completa de ambos lóbulos inferiores. Se identifican áreas de vidrio esmerilado parcheadas en lóbulo superiores sin claros signos de condensación. No se observa neumotórax. Barras de fijación y tornillos transpediculares en columna dorsal. Vía venosa subclavia derecha con extremo distal en vena cava superior. Masa de partes blandas en la pared torácica derecha con compromiso lítico del cuerpo de la 3 y 4 costilla. Masa de partes blandas escapular izquierda. Proceso destructivo vertebral superior y la región más inferior visible. Colección posterior parcialmente visualizada en los cortes disponibles. Barras de fijación de columna.
Impresión: Moderado derrame pleural bilateral, con atelectasia completa de ambos lóbulos inferiores. Áreas de vidrio esmerilado parcheadas en forma bilateral, hallazgos que se pudiesen estar en el contexto de un cuadro inflamatorio - infeccioso. Adenopatías mediastínicas. Metástasis vetebrales y de pared torácica.